INFORME DE TC DE TÓRAX
HALLAZGOS: Densidades reticulares intralobulillares bilaterales de distribución cortical y peribroncovascular, discretamente mayor en los lóbulos inferiores, aunque con respeto relativo de los senos costofrenicos posteriores. Este patrón reticular se asocia a bronquíoloectasias por tracción lo que sugiere desarrollo de fibrosis. No se observa panalización. No se identifican nodulillos centrolobulillares. Los cortes en espiración no demuestran áreas de atrapamiento aéreo. El árbol traqueobronquial principal se observa permeable. En mediastino medio se observa algunos linfonodos discretamente aumentados de tamaño como es habitual de ver en cuadros de enfermedad pulmonar difusa. Placas calcficadas en las paredes aórticas. Cámaras cardíaca de tamaño normal.
IMPRESIÓN: Enfermedad pulmonar difusa con elementos de fibrosis. Ateromatosis cálcica aórtica.